Tomografía computada de tórax

Hallazgos:
Árbol traqueo bronquial principal permeable. Leve cantidad de secreciones que ocupan parcialmente el lumen de la mitad inferior de la tráquea torácica. En el plano de la cisura mayor izquierda hay una imagen ovalada, hipodensa, sin realce tras la administración de contraste, de 3 cm, que probablemente corresponda a un lóculo de derramen en ubicación intracisural. Hay un derrame pleural bilateral de leve cuantía, sin realce significativo de las hojas pleurales. En la periferia del segmento anterior del lóbulo superior izquierdo hay una lesión pulmonar cavitada de pared irregular, de 3 cm. En ambos campos pulmonares se observa trayectos tubulares, con densidad de partes blandas periféricos que deben corresponder a secuelas post instalación de drenajes pleurales. No se observa neumotórax ni neumomediastino. La aorta torácica y arteria pulmonar presentan calibre normal. Sonda enteral por esófago torácico su extremo distal hacia el abdomen. Corazón de tamaño normal. A izquierda se observa fractura del arco costal posterior desde la primera hasta la décima costillas y arco costal anterior de la primera hasta la novena costilla. A derecha se observa fractura de los arcos costales anteriores de 6.7 y 8. Las fracturas costales descritas a izquierda presentan distinto grado de conminución y signos de consolidación ósea, exuberante a nivel de los arcos anteriores. En forma incidental, en los cortes que incluyen hemiabdomen superior muestran un engrosamiento irregular de aspecto nodular de la glándula suprarrenal derecha.

Impresión diagnóstica:
La lesión cavitada descrita en el lóbulo superior izquierdo puede corresponder a evolución de laceración pulmonar, comparar con estudios previos. La imagen hipodensa descrita en el plano cisural mayor a izquierda impresiona corresponder a derrame loculado intracisural. Leve derrame pleural bilateral, sin demostrarse engrosamiento pleural. Fracturas costales bilaterales, según lo descrito. Engrosamiento nodular de la glándula suprarrenal derecha ¿secuela de hemorragia suprarrenal? Se sugiere comparar con estudios previos.